TC de tórax

Descripción de hallazgos:
Árbol traqueo bronquial principal permeable. Enfisema centrolobulillar y paraseptal, de similar cuantía y distribución que en examen previo. Opacidades reticulares intralobulillares asociado a bronquioectasias y bronquiolectasias por tracción de predominio bibasal. Panalización bilateral, de distribución periférica, con un gradiente apico basal, mayor hacia las bases y a derecha de leve mayor cuantía que en el examen previo. Han aparecido dos focos de relleno alveolar peribronquiales en el segmento basal posterior de LII, nodulares y con broncograma aéreo que mide 18 y 28 mm de diámetro, de contornos irregulares, algunos de ellos lobulados y otros espiculados. Superficies pleurales y pericardio sin alteraciones. No se observa derrame pleural. Corazón de tamaño normal. Ateromatosis calcificada de la aorta, vasos supra aórticos y arterias coronarias. Grandes vasos mediastínicos de trayecto conservado. Dilatación de aorta ascendente, mide 44 mm de diámetro, sin cambios. Tronco de la arteria pulmonar de calibre normal. Adenopatía paratraqueal inferior derecha, sin variaciones de tamaño. No se identifica lesiones óseas traumáticas ni destructivas.

Impresión:
Enfermedad pulmonar fibrosante de patrón UIP asociado a enfisema, con leve progresión de la fibrosis al comparar con estudio previo. Nódulos pulmonares en el lóbulo inferior izquierdo, que plantean el diagnóstico diferencial entre un compromiso infeccioso, neumonía organizada y enfermedad neoplásica. Se sugiere controlar en 4 - 6 semanas. Ateromatosis aórtica y coronaria.